HALLAZGOS: Vía aérea principal permeable. No se observan focos de condensación ni derrame pleural. Tres nódulos pulmonares de 3 mm (imágenes 56, 77 y 116). No se observa nódulos sospechosos. Grandes vasos mediastínicos de calibre normal. Corazón de tamaño normal. Linfonodos mediastínicos e hiliares de tamaño normal. Esqueleto torácico sin lesiones destructivas. Disminución difusa de la densidad hepática, compatible con esteatosis.
IMPRESIÓN: Pequeños nódulos pulmonares de naturaleza indeterminada.